Descripción de hallazgos: Árbol traqueo bronquial principal permeable. Volúmenes pulmonares conservados, sin imágenes de condensación. Ascenso del hemidiafragma derecho con algunas bandas atelectásicas en el lóbulo inferior ipsilateral. No hay derrame pleural. Corazón de tamaño normal, sin derrame pericárdico. Aorta torácica, troncos supraaórticos y arteria pulmonar permeables y de calibre normal. No observo adenopatías axilares, hiliares ni mediastínicas.
Impresión diagnóstica: Ascenso del hemidiafragma derecho, con algunas bandas atelectásicas en el lóbulo inferior ipsi lateral.